Informe de TC de tórax
Hallazgos: Examen técnicamente adecuado, con buena opacificación de la arteria pulmonar y sus ramas. Se observan defecto de llene endovasculares con trombo hipodenso en el tronco de la arteria pulmonar derecha y sus ramas. Tronco de la arteria pulmonar de 21 mm de diámetro. Relación VD/VI < 1. Ambos valores en rango normal. No se observan linfonodos mediastínicos aumentados de tamaño. Corazón de tamaño normal. Superficies pleurales y pericardio sin alteraciones. Árbol traqueo-bronquial principal permeable. Opacidades mal definidas de base pleural en el lóbulo inferior derecho compatibles con focos de infarto,. Esqueleto torácico sin lesiones.
Impresión diagnóstica: Hallazgos compatibles con tromboembolismo pulmonar derecho asociado a áreas de infarto en el lóbulo inferior derecho y sin signos de sobrecarga del ventrículo derecho.